Tomografía computada de tórax

Antecedentes:
Nódulo pulmonar derecho.

Descripción de hallazgos:
Tráquea y bronquios permeables. Leve engrosamiento bronquial bilateral. No se observan focos de condensación. No se observan nódulos sospechosos. La imagen nodular visible en la radiografía corresponde a la proyección de vasos pulmonares (vena pulmonar inferior). Opacidades lineales de aspecto residual basal bilateral. No se observa derrame pleural. Aorta torácica y arteria pulmonar de calibre conservado. Corazón aumentado de tamaño a expensa de las aurículas. No se observan adenopatías hiliares o mediastínicas. Linfonodos cervicales inferiores axilares normales. Estructura ósea sin lesiones destructivas o infiltrativas.

Impresión:
No se observan nódulos sospechosos en este examen. Cardiomegalia.